Informe de TC de tórax
Hallazgos: Tráquea y bronquios principales permeables. Pequeños nódulos pulmonares, con diámetros entre 3 y 4 mm en plano cisural menor derecho, segmento anterior del lóbulo superior derecho y segmento anterior del lóbulo superior izquierdo. No observo enfermedad intersticial pulmonar. Tenue engrosamiento septal en segmento lateral del lóbulo medio. Linfonodos mediastínicos aumentados de tamaño en la región subcarinal, de hasta 10 mm de diámetro menor. Corazón, grandes vasos, de calibre y trayecto normal, calcificaciones en arco aórtico y arterias coronarias, escasas calcificaciones en plano aórtico y mitral. No observo lesiones óseas.
Impresión diagnóstica: Pequeños nódulos pulmonares de aspecto indeterminado. Adenopatías mediastínicas. Esclerosis valvular aórtica.